Descripción de hallazgos: Árbol traqueo-bronquial principal permeable. Persisten las bronquiectasias cilíndricas bilaterales, de predominio en lóbulos inferiores y lóbulo medio, asociadas a la presencia de fenómenos de impactación mucosa en vía aérea periférica. También se mantienen los nódulos centrolobulillares en vidrio esmerilado bilaterales, algunos en conglomerados con morfología en árbol en brote. No se observa focos de condensación. Cambios postquirúrgicos y material de sutura en mediastino y en la superficie medial del lóbulo superior derecho, asociado a cicatriz, sin cambios significativos. No se identifican signos de recidiva local. Tampoco colecciones. Se ha resuelto el derrame pleural derecho. No se observa engrosamiento pleural ni neumotórax. Grandes vasos mediastínicos de trayecto y calibre conservados. Ateromatosis calcificada aórtica. Corazón de tamaño normal. No se observa engrosamiento ni derrame pericárdico. No se demostró adenopatías hiliares ni mediastínicas. No se identifican lesiones óseas traumáticas ni destructivas. Cambios degenerativos en columna dorsal.
Impresión diagnóstica: Extensas bronquiectasias y signos de bronquiolitis infecciosa de predominio lóbulos inferiores, sin cambios significativos respecto a control previo. Dentro del diagnóstico diferencial a considerar infección crónica por micobacterio atípico. Resolución del derrame pleural. Cambios post quirúrgicos mediastínicos y paramediastínicos derechos.